TC de tórax
Hallazgos: Aorta torácica permeable, sin imágenes parietales espontaneamente hiperdensas ni flap de disección. En la aorta ascendente se identifica tres imágenes hipodensas en el lumen, adheridas a la pared compatibles con trombos. Actualmente, no se visualiza el trombo de la aorta abdominal a nivel del origen de la arteria mesentérica superior y el componente que ocluía dicha rama ha disminuido significativamente. Pequeña dilatación sacular en el istmo aórtico de una longitud aproximada de 7 mm y una profundidad de 4 mm. Extensas placas de ateroma parcialmente calcificadas y de superficie irregular en el arco aórtico y aorta descendente. Troncos supraaórticos y tronco celiaco permeables, con algunas placas de ateroma, especialmente en la arteria subclavia izquierda. Tronco de la arteria pulmonar de calibre conservado, sin imágenes sugerentes de trombos en las ramas arteriales pulmonares centrales. Corazón de tamaño conservado. Leve derrame pericárdico, espontaneamente hiperdenso. Extensas calcificaciones en arterias coronarias. Linfonodos mediastínicos de tamaño conservado. Tráquea y bronquios fuentes permeables, con algunas secreciones en el lumen de la tráquea. Tubo traqueal con extremo a 35 mm de la carina. Ha aparecido condensación y atelectasia parcial de los lóbulo inferiores y algunas opacidades nodulares y en vidrio esmerilado peribroncovasculares en el lóbulo medio. Leve derrame pleural bilateral. Enfisema paraseptal y centrolobulillar bilateral. Cateter venoso yugular derecho con extremo en vena cava superior. Sonda enteral con extremo infradiafragmático.
Impresión: Trombosis móvil adherida a la aorta ascendente. Minimo derrame pericárdico. Condensación y atelectasia parcial de los lóbulos inferiores. Leve derrame pleural bilateral. Extensa ateromatosis cálcica aórtica, con placas de aspecto vulnerable y ateromatosis de arterias coronarias y troncos supraaórticos.